Informe de TC de tórax

Hallazgos:
Se logra adecuado contraste a nivel de arteria pulmonar y sus ramas segmentarias. Defecto de llene endoluminal a nivel de arteria para segmento lingular, arteria para segmento basal posterior y lateral izquierdo y para segmentos basal posterior y lateral derecho, compatible con trombos. Arteria pulmonar de calibre normal, mide 27 mm. La relación ventriculo derecho - izquierdo es menor a 1 y no se observa desviación del tabique. Grandes vasos mediastínicos de trayecto y calibre normal. Árbol tráqueo-bronquial principal permeable. Se observan áreas de condensación en segmentos basales de lóbulos inferiores y en la língula, mayor a izquierda. Bandas atelectásicas basales bilaterales No se observa derrame pleural. No se observa linfonodos mediastínicos aumentados de tamaño. Corazón de tamaño normal.

Impresión:
Hallazgos compatibles con tromboembolismo pulmonar a nivel segmentario, sin signos de sobrecarga derecha. Áreas de condensación bibasales compatibles con zonas de infarto o hemorragia.